DESCRIPCIÓN DE HALLAZGOS:
En la región superior del hemitórax izquierdo se observa una masa de aspecto neoplásico que mide 9,3 x 7,4 x 6,7 cm en los diámetros céfalo-caudal, anteroposterior y transversal respectivamente. Esta lesión se introduce ampliamente en el mediastino, comprometiendo el tejido adiposo y contactando la tráquea y el esófago en su pared lateral izquierda, estructuras que se observan desplazadas a derecha. Hacia superior la masa alcanza hasta la base del cuello, se relaciona íntimamente con los vasos subclavios izquierdos, los cuales se definen sólo parcialmente debido a que se confunden con la masa previamente descrita. El cayado aortico también se encuentra en íntima relación y contactando la masa, sin existir un plano de clivaje claro con esta. En el parénquima pulmonar compromete el segmento apicoposterior del lóbulo superior izquierdo, con una prolongación de aspecto tubular que sigue las estructuras broncovasculares hacia inferior. Sin uso de contraste endovenoso se observa tenue hiperdensidad periférica izquierda y estructura algo heterogénea. Los contornos de la lesión se encuentran bien definidos. Adenopatía mediastínica paraaórtica de 1,2 cm de diámetro. Tráquea y bronquios principales permeables. Enfisema pulmonar centrolobulillar y paraseptal con bulas de hasta 3,2 cm de diámetro. Adyacente a la cisura menor se observa una opacidad nodular de 6 mm y en el segmento anterior del lóbulo superior izquierdo se visualiza un nódulo de 3 mm. No se observa derrame pleural. Corazón de tamaño normal. Glándulas suprarrenales sin alteración.

IMPRESIÓN:
Masa pulmonar apical izquierda de aspecto neoplásico con evidencias de invasión del tejido adiposo mediastínico en la región superior y contacto con la tráquea, el esófago en la pared lateral izquierda y los grandes vasos, específicamente el cayado aórtico y los vasos subclavios izquierdos. Pequeños nódulos pulmonares de aspecto tomográfico indeterminado. Enfisema pulmonar.